TC DE TÓRAX
HALLAZGOS: Vía aérea principal permeable. Aumento de atenuación en vidrio esmerilado de la región lateral de los lóbulos medio e inferior derecho, asociado a atelectasias subsegmentarias y áreas de fibrosis que impresionan estar en relación a cambios post quirúrgicos de la pared torácica anterior derecha, sin variaciones respecto a estudio previo. No se observa nódulos sospechosos. No se observa derrame pleural. Corazón de tamaño normal. No se observa derrame pericárdico. Grandes vasos mediastínicos de calibre y trayectos normales. Algunos linfonodos retrocrurales de hasta 8 mm, presentes en examen previo. Resección de los segmentos anteriores de la 5ta a la 10ª costilla derecha. Resto de estructuras óseas intratorácicas sin lesiones destructivas. Persiste adelgazamiento de las partes blandas de la pared toracoabdominal derecha, con estrecho contacto del segmento IV hepático con la piel.
IMPRESIÓN: Cambios post quirúrgicos de pared torácica derecha, sin variaciones respecto a estudio previo.